Informe de TC de tórax

Hallazgos:
Árbol traqueo-bronquial principal permeable. Escasas secreciones traqueales. Se identifican signos de enfermedad pulmonar intersticial caracterizado por un patrón reticular periférico y vidrio esmerilado de predominio periférico con algunos focos de fibrosis caracterizado por bronquiectasias y bronquolectasias por tracción. No se observa penalización ni gradiente apico basal categórico. En las bases se observa tenue patrón de atenuación en mosaico. El compromiso reticular ha aumentado discretamente con respecto a examen previo. No se identifica imágenes de condensación. En el segmento basal lateral del lóbulo inferior izquierdo, se observa un nódulo sólido subpleural de 5 mm, sin variaciones de tamaño, inespecífico. No se identifica derrame pleural. Corazón de tamaño normal. Pericardio sin alteraciones. Grandes vasos mediastínicos de calibre y trayecto conservados. Corazón de tamaño normal. No se observa linfonodos mediastínicos aumentados de tamaño. Estructura ósea sin lesiones traumáticas ni infiltrativas.

Impresión:
Enfermedad pulmonar intersticial fibrosante, con patrón indeterminado para UIP, con leve progresión. Nódulo pulmonar basal izquierdo, inespecífico.